Hallazgos: Árbol tráqueo-bronquial principal permeable. Grandes vasos mediastínicos de trayecto y calibre normal. Ateromatosis calcica aórtica. Pulmones bien insuflados, sin imágenes de condensación. Nódulo de 4,5 mm en segmento basal lateral del lóbulo pulmonar inferior izquierdo. Pequeño nódulos calcificados menores de 2 mm en segmento anterior del lóbulo superior derecho y superior del lóbulo inferior derecho. No se observa derrame pleural. No se observa linfonodos mediastínicos aumentados de tamaño. Corazón de tamaño normal. Esófago de diámetro conservado, con contenido liquido.
Impresión diagnóstica: Pequeño nódulo sólido de naturaleza indeterminada. Nódulos calcificados de naturaleza benigna. Ateromatosis calcica aórtica.